Descripción de hallazgos: Vía aérea principal permeable. Divertículo traqueal posterolateral derecho. No se observa focos de condensación ni nódulos pulmonares. No se identifica derrame pleural. Grandes vasos mediastínicos permeables y de calibre normal. Corazón de tamaño normal, no se observa derrame pericárdico. Tampoco se identifican adenopatías. Sin lesiones óseas de carácter agresivo.
Impresión: Sin evidencias de diseminación torácica.